Hallazgos: Árbol traqueo bronquial principal permeable. Pulmones adecuadamente insuflados, sin imágenes de condensación. Pequeño nódulo de 2,5 mm en el lóbulo inferior izquierdo, segmento lateral, visible desde el año 2008, sin cambios. Al menos 4 nódulos calcificados entre 2 y 4 mm en el lóbulo inferior derecho, segmento medial. Pequeñas bandas atelectásicas basal derecha. Superficies pleurales y pericardio sin alteraciones. Corazón de tamaño normal. Grandes vasos mediastínicos de trayecto y calibre normales. El tronco de la arteria pulmonar mide 29 mm, la aorta ascendente 34 mm y la aorta descendente 28 mm. Adenopatías periesofágicas y retrocrurales de hasta 19 mm de diámetro mayor. Adenopatías cervicales inferiores izquierdas, la de mayor tamaño de 25 mm. Esqueleto torácico sin lesiones. Esófago moderadamente distendido en su trayecto torácico, sin engrosamientos parietales evidentes. Nódulo tiroideo derecho de 7 mm.
Impresión diagnóstica: Adenopatías retrocrurales, periesofágicas y cervicales inferiores sospechoso de enfermedad ganglionar metastásica.